TC de tórax
Descripción de hallazgos: Árbol traqueo bronquial principal permeable. Pulmones sin imágenes de condensación. No se identifican nódulos pulmonares de aspecto sospechoso. No se observa derrame pleural. Pericardio fino. Grandes vasos mediastínicos de trayecto y calibre normal. Placas calcificadas en vasos supraaórticos. Corazón de tamaño normal. Extensas calcificaciones en vasos coronarios. Linfonodos mediastínicos menores de 10 mm. Linfonodos paracardíacos (4) bilaterales de hasta 6 mm. Imagen lítica en el aspecto posterior del cuerpo vertebral de T12.
Impresión: Pequeños linfonodos paracardíacos bilaterales, indeterminados. Lesión lítica en cuerpo vertebral dorsal, de naturaleza indeterminada. Ateromatosis coronaria y de vasos supraorticos.